HALLAZGOS: Masa de aspecto neoplásico en el lóbulo superior derecho de 5.6 x 4.2 x 3.3 cm en los ejes coronal, AP y transversal, de contornos lobulados, rodeado de una halo de vidrio esmerilado y con extensión a la región hiliar. La lesión ocluye los bronquios para los sgmentos apical y posterior del LSD. La imagen de partes blandas relacionada a la lesión alcanza las vecindades de la carina En el segmento apicoposterior del lóbulo superior izquierdo se identifica otra masa que mide 2.8 x 2.5 x2.1 en los mismos ejes. En el mediastino se observan adenopatías grandes, bilaterales, de hasta 4 cm, de estructura heterogénea. La adenopatía paratraqueal derecha de mayor tamaño se confunde con la masa del LSD adyacente. Adenopatía en la cadena mamaria derecha. Nódulo de 6 mm en la língula. Nódulo de 5 mm basal lateral izquierdo, adyacente a la superficie del diafragma. Lesiones focales sólidas irregulares parcialmente calcificadas en ápice derecho, de aspecto cicatricial. Enfisema centrolobulillar bilateral. Superficies pleurales y pericardio sin alteraciones. Corazón de tamaño normal. Grandes vasos mediastínicos de trayecto y calibre normales. El tronco de la arteria pulmonar mide 25mm Esqueleto torácico sin lesiones. Engrosamiento nodular de la glándula suprarrenal izquierda, de estructura heterogénea. Lesiones focales hepáticas hipodensas, con mayor probabilidad quistes. Lesión hipodensa costal izquierda de aspecto no agresivo.
IMPRESIÓN DIAGNÓSTICA: Masas pulmonares bilaterales de aspecto neoplásico. Adenopatías mediastínicas bilaterales de aspecto metastásico. Nódulos pulmonares izquierdos de naturaleza indeterminada. Enfisema pulmonar. Nódulo suprarrenal izquierdo sospechoso de compromiso secundario.